TOMOGRAFÍA COMPUTADA DE TÓRAX

DESCRIPCIÓN DE HALLAZGOS:
Árbol traqueo-bronquial principal permeable. Ha disminuido las opacidades de condensación y atelectasia basal derecha. Actualmente se observan gruesas bandas atelectásicas en el lóbulo medio y en el lóbulo inferior. Se ha resuelto el derrame pleural derecho. Banda atelectásicas subsegmentarias en la língula y lóbulo inferior izquierdo. No se observa derrame pleural izquierdo. No se observan nódulos mayores de 3 mm. Corazón de tamaño normal. Pericardio sin alteraciones. Grandes vasos mediastínicos de trayecto y calibre normales. No se observan adenopatías hiliares o mediastínicas. En el mediastino superior y paratraqueal izquierdo se observan linfonodos prominentes, sin embargo menores de 10 mm en el eje menor, y similares al estudio previo. Ganglio axilar derecho levemente aumentado de tamaño, mide 11 mm el eje mayor, sin cambios. Esqueleto torácico sin lesiones traumáticas ni destructivas.

IMPRESIÓN:
Disminución de la atelectasia-condensación basal derecha. Resolución del derrame pleural derecho. Resto del estudio sin cambios.